Tomografía computada de tórax
Descripción de hallazgos: Árbol traqueo-bronquial principal permeable. Pulmones adecuadamente insuflados, sin imágenes de condensación ni nódulos mayores de 5 mm. Pequeño nódulo calcificado de 2 mm en el segmento anterior de lóbulo superior derecho (imagen 138), benigno, sin cambios. Superficies pleurales y pericardio sin alteraciones. Corazón de tamaño normal. Grandes vasos mediastínicos de trayecto y calibre normales. No se observa linfonodos mediastínicos aumentados de tamaño. Esqueleto torácico sin lesiones traumáticas ni infiltrativas evidentes. No se visualiza la glándula tiroides. Pequeña hernia hiatal.
Impresión diagnóstica: Examen sin evidencia de diseminación intratorácica de primario conocido. Pequeña hernia hiatal.